Antecedentes clínicos: Daño hepático crónico de etiología en estudio, evaluación pre trasplante.
Descripción de hallazgos: Vía aérea principal permeable. No se observa focos de condensación ni nódulos pulmonares de aspecto sospechoso. Leve enfisema pulmonar de predominio paraseptal. Algunas opacidades en vidrio esmerilado subpleurales de predominio basal, inespecíficas, posiblemente hipoventilatorias. Derrame pleural izquierdo laminar. Grandes vasos mediastínicos permeables y de calibre conservado. Placas de ateroma hipodensas aórticas. Corazón de tamaño normal. Calcificaciones coronarias. En el mediastino anterior se identifica un nódulo bien delimitado ovalado con densidad de liquido, mide 26 mm, de aspecto agresivo, impresiona corresponder a un receso pericárdico. Linfonodos subcarinales de hasta 12 mm. Muy pequeños nódulos hipodensos tiroideos. Esqueleto sin lesiones infiltrativas.
Impresión: Leve enfisema pulmonar. Derrame pleural laminar izquierdo. Ateromatosis aortocoronaria.